Hallazgos:
Árbol tráqueo-bronquial principal permeable. Grandes vasos mediastínicos de trayecto y calibre normal. No se observan focos de condensación ni nódulos pulmonares sospechosos. No se identifica derrame pleural ni pericárdico No se observan adenopatías mediastínicas. Corazón de tamaño normal. No se observan lesiones óseas torácicas traumáticas ni destructivas.

Impresión diagnóstica:
Examen sin hallazgos de significado patológico.